HALLAZGOS: Árbol tráqueo-bronquial principal permeable. Grandes vasos mediastínicos de trayecto y calibre normal. No se observa linfonodos mediastínicos aumentados de tamaño. Pulmones bien insuflados, sin imágenes de condensación pulmonar. Delgada banda atelectásica lineal en la base izquierda. Opacidades reticulares hacia el aspecto posterior de ambos lóbulos inferiores. Tenues opacidades en vidrio esmerilado, perifericas, en el segmento anterior del lóbulo superior derecho. IImagen ovalada, calcificada de 7mm en el lóbulo medio. Imagen quística aerea de 6mm en el lóbulo inferior derecho y otras agrupadas en el aspecto medial del lóbulo superior izquierdo. Pequeño nódulo de 2mm en el segmento superior del lóbulo inferior izquierdo, inespecífico. No se observa derrame pleural ni neumotórax. Corazón de tamaño normal, sin derrame pericárdico. Estructura ósea evaluable, sin hallazgos sugerentes de lesión traumática.
IMPRESIÓN: Foco de vidrio esmerilado, tenue, en LSD, podrían ser de origen contusional, según antecedentes clinicos.